Descripción de hallazgos:
Árbol traqueo-bronquial principal permeable. Pulmones sin imágenes de condensación ni nódulos mayores a 4 mm. Moderado a severo enfisema centrolobulillar y paraseptal de predominio en lóbulos superiores. Bandas atelectásicas apicales de aspecto cicatricial. Superficies pleurales y pericardio sin alteraciones. Corazón de tamaño normal. Ateromatosis aortica. Grandes vasos mediastínicos de trayecto y calibre normales y permeables. Adenopatía paratraqueal derecha de 7 mm (imagen 64), previamente medía 7.5 mm. Adenopatía paratraqueal derecha de 6 mm (imagen 107), sin cambios. Adenopatía paratraqueal derecha de 7 mm (imagen 105), sin cambios. Tiroides heterogénea con nódulos de hasta 4 mm, sin cambios respecto a estudio previo. Esqueleto torácico sin lesiones óseas traumáticas ni destructivas evidentes.

Impresión diagnóstica:
Adenopatías mediastínicas, sin cambios significativos respecto a estudio previo. Moderado a severo enfisema pulmonar. Ateromatosis aortica. INFORME PACIENTE PROTOCOLO SEGÚN RECIST V 1.1 LESIONES TARGET Nº Órgano Subsitio Medidas (mm) 1 mediastino Paratraqueal derecha IM 105 7 Sumatoria Total 7 LESIONES NO TARGET Nº Órgano Subsitio 1 mediastino Paratraqueal derecha IM 73 Presente 2 mediastino Paratraqueal derecha IM 107 Presente LESIONES NUEVAS NO